Tomografía computada de tórax
Hallazgos: Pulmones bien insuflados. Enfisema pulmonar centrolobulillar y paraseptal en las regiones superiores de ambos pulmones. Opacidades lineales de aspecto cicatricial en el lóbulo superior derecho asociado a dilatación bronquial. Persiste pequeño nódulo pulmonar calcificado en el segmento superior del lóbulo inferior derecho, sin variación. No han aparecido nuevos nódulos. Superficies pleurales sin alteraciones. Árbol tráqueo-bronquial principal permeable. Grandes vasos mediastínicos de trayecto y calibre normal. Ateromatosis aórtica, de arterias coronarias y en arteria subclavia izquierda. Catéter subclavio izquierdo cuyo extremo distal se encuentra en vena cava superior. No se observa derrame pleural. No se observan linfonodos mediastínicos ni hiliares aumentados de tamaño. Corazón de tamaño normal. Gastrectomía total.
Impresión diagnóstica: Examen sin hallazgos sugerentes de diseminación secundaria intratorácica de su enfermedad de base. Enfisema pulmonar.